Informe de TC de tórax
Hallazgos: Árbol traqueo-bronquial principal permeable. Pulmones sin imágenes de condensación ni nódulos sospechosos. Superficies pleurales y pericárdicas sin alteraciones. Corazón de tamaño normal. Grandes vasos mediastínicos de trayecto y calibre normales. Placas ateromatosas parcialmente calcificadas aórticas, de vasos supraaórticos y coronarios. No se observa linfonodos mediastínicos aumentados de tamaño. Esqueleto torácico sin lesiones evidentes. Pequeñas hernias diafragmáticas posteriores bilaterales con contenido adiposo. HALLAZGOS: Ateromatosis aortocoronaria.